Descripción de hallazgos: Tráquea y bronquios principales permeables. No se identifican focos de condensación. Nódulos calcificados conocidos benignos. No han aparecido otros nódulos. Superficies pleurales y pericardio sin alteraciones. Corazón tamaño normal. Ateromatosis cálcica de arterias coronarias. Grandes vasos mediastínicos de trayecto y calibre conservados. Ateromatosis calcificada del arco y aorta descendente. No se identifican linfonodos mediastínicos aumentados de tamaño, algunos linfonodos mediastínicos están calcificados. Esqueleto torácico sin lesiones de aspecto agresivo. Alambres de esternotomía continuos. Clips de revascularización miocárdica. Marcapaso en la región pectoral izquierda, con electrodos continuos y sin cambios de posición. Se ha instalado un reservorio quimioterapia en región pectoral derecha, con extremo distal en vena cava superior. Tiroides levemente aumentada de tamaño, con pequeños nódulos hipodensos bilaterales. Ginecomastia bilateral.
Impresión diagnóstica: Examen sin evidencia de diseminación torácica de primario conocido. Ateromatosis aorto-coronaria. Bocio nodular.